TC de tórax

Hallazgos:
La vía aérea central permeable, no observo bronquiectasias. Parénquima pulmonar de volumen y arquitectura conservados. No observo imagen de condensación ni atelectasia. Superficies pleurales, y el pericardio no muestran alteraciones. Nódulo de 4 mm en lóbulo superior izquierdo (imagen 63), con características de linfonodo típico. Nódulo de 4 m en lóbulo inferior izquierdo (imagen 224) con características de linfonodo. Corazón y vasos del mediastino de calibre y trayecto normales. No hay adenopatías mediastínicas.

Impresión diagnóstica:
Pequeños nódulos pulmonares, de aspecto benigno (linfonodos).